Tomografía computada de tórax

Hallazgos:
Se compara con examen previo de Agosto del 2012. Árbol tráqueo-bronquial principal permeable. Grandes vasos mediastínicos de trayecto y calibre normal. Placas de ateroma calcificado en aorta. Pulmones bien insuflados, persisten los nódulos pulmonares distribuidos en forma difusa, sin cambios significativos. La condensación del segmento anterior del LSI que medía 5 cm actualmente mide 5.7 cm. en el eje mayor. Condensación ubicada en el segmento anterior del LSI, sin variación significativa. Adenopatías mediastínicas sin variaciones significativas. Aumento significativo de tamaño de adenopatías supraclaviculares y axilares bilaterales. Adenopatía retrocrural. No se observa derrame pleural. Corazón de tamaño normal. Vía venosa central normo-posicionada.

Impresión diagnóstica:
Control de Linfoma. Nódulos pulmonares sin cambios. Aumento leve de tamaño de la condensación descrita en el LSI. Adenopatías supraclaviculares y axilares bilaterales. Ateromatosis calcica de la aorta.